Informe de TC de tórax
Hallazgos: Árbol tráqueo-bronquial principal permeable. Grandes vasos mediastínicos de trayecto y calibre normal. Pulmones bien insuflados, sin imágenes de condensación. Nódulo pulmonar sólido de 11 mm adosado a la cisura, .en el segmento anterior del lóbulo superior derecho, Nódulo pulmonar sólido de 6 mm adosado a la cisura en el segmento superior del lóbulo inferior izquierdo. Nódulos pulmonares calcificados bilaterales menores de 5 mm. Áreas focales con patrón reticular y tenue vidrio esmerilado en lóbulo inferior derecho adyacente a osteofitos en columna dorsal. Opacidades lineales basales derecha de aspecto atelectásico. No se observa derrame pleural. Se observa linfonodos mediastínicos paraaórticos y paratraqueales menores de 1 cm de diámetro en el eje menor, algunos de ellos calcificados. Corazón de tamaño normal. Cambios degenerativos de columna dorsal.
Impresión: Nódulos pulmonares sólidos de naturaleza indeterminada, posiblemente Linfonodos intrapulmonares Nódulos calcificados bilaterales de aspecto benigno Pequeños focos de fibrosis pulmonar en relación a cambios degenerativos de columna dorsal.